DESCRIPCIÓN DE HALLAZGOS: Árbol traqueo-bronquial principal permeable. Moderado enfisema centrolobulillar de predominio en lóbulos superiores. No se observan imágenes de condensación. Ha aparecido una opacidad nodular alargada de 8 mm en el segmento apicoposterior del lóbulo superior izquierdo. Atelectasias subsegmentarias bibasales, en LM y língula. Superficies pleurales y pericardio sin alteraciones. Corazón de tamaño normal. Grandes vasos mediastínicos de trayecto y calibre normales. Calcificaciones parietales en aorta descendente, troncos supraaórticos y coronarias. No se observan linfonodos mediastínicos aumentados de tamaño. Esqueleto torácico sin lesiones destructivas. Fracturas costales izquierdas de aspecto antiguo. Imágenes hepáticas hipodensas de aspecto quístico, la mayor de 22 mm en segmento VI.
IMPRESIÓN: Opacidad nodular en el LSI de naturaleza indeterminada. Enfisema pulmonar. Ateromatosis cálcica aorto-coronaria y de troncos supraaórticos.